TOMOGRAFÍA COMPUTADA DE TÓRAX

DESCRIPCIÓN DE HALLAZGOS:
Tráquea y bronquios principales permeables, estenosis severa del bronquio principal izquierdo, debido a conglomerado de adenopatías. En el segmento inferior de la língula, y comprometiendo el segmento antero medial del lóbulo inferior izquierdo, hay una masa espiculada de 3,2 cm. Adenopatías conformando un conglomerado en el hilio pulmonar izquierdo, región sub aórtica para traqueal y subcarinal, el cual determina oclusión bronco vascular en el hilio izquierdo. También hay adenopatías paratraqueales derecha y en la región supra aórtica. Derrame pericárdico laminar. No observo derrame pleural. Nódulo mixto en segmento posterior del lóbulo superior izquierdo adosado a la pleura, mal delimitado, que pudiera ser de origen inflamatorio infeccioso. Pequeños nódulos de 4 a 5 mm en lóbulo superior derecho y lóbulo inferior izquierdo de aspecto indeterminado. Engrosamiento en los septos inter lobulillares en lóbulo inferior derecho, de aspecto liso, en língula y lóbulo inferior derecho. No observo lesiones óseas destructivas.

IMPRESIÓN:
Neoplasia broncogénica con intensos implantes nodales mediastínicos inclusive contra laterales. Nódulos pulmonares de aspecto indeterminado. Hallazgos sugerentes de linfangitis en la língula y lóbulo inferior derecho. Hay signos de progresión con respecto a tomografía computada previa.